Informe de TC de tórax
Hallazgos: Árbol traqueo-bronquial principal permeable. No se observa imágenes de condensación ni nódulos sospechosos. Trazas de enfisema centrolobulillar. Superficie de pleural y pericardio sin alteraciones. Corazón de tamaño normal. Grandes vasos mediastínicos de calibre y trayecto conservados. No se identifica linfonodos mediastínicos aumentados de tamaño. No se observan lesiones óseas infiltrativas ni destructivas. Hernia hiatal por desplazamiento. Aumento de tamaño de la glándula tiroides.
Impresión: Control de cáncer testicular operado sin signos de diseminación torácica. Hernia hiatal. Bocio.